TC DE TÓRAX
DESCRIPCIÓN DE HALLAZGOS: Tráquea y bronquios principales permeables, de calibre normal. Bandas atelectásicas en lóbulos inferiores, en segmento posterior del lóbulo superior derecho y en língula inferior. No se observa imágenes de condensación nódulos pulmonares sospechosos mayores de 4 mm. Pericardio fino, sin derrame. No se observa derrame pleural significativo. Corazón de tamaño normal. Dispositivo tipo Amplatzer de cierre septal interauricular. Calcificaciones coronarias. Tronco de la arteria pulmonar de calibre aumentado, mide 35 mm. Aorta de calibre y trayecto normal, con tenue calcificación en segmento descendente. No se observa linfonodos mediastínicos mayores de 10 mm. Linfonodo epipericárdico de 3 mm, inespecífico. Linfonodo precavo de 10 mm en su eje axial menor. Esqueleto torácico sin lesiones destructivas. Leve espondilosis de columna vertebral dorsal. Esteatosis hepática.
IMPRESIÓN DIAGNÓSTICA: Dilatación del tronco de la arteria pulmonar. Ateromatosis aortocoronaria.